TC de tórax

Hallazgos:
Arbol tráqueo bronquial principal permeable. Grandes vasos mediastínicos de trayecto y calibre normal. Pulmones bien insuflados sin focos de condensación. Nódulo calcificado de 3 mm. en el segmento apical del lóbulo superior derecho sin cambios respecto a examen previo. No se observa derrame pleural ni neumotórax. No se observan linfonodos mediastínicos aumentados de tamaño. Corazón de tamaño normal. No se observa derrame pericárdico. Pequeña lesión descrita en cuerpo vertebral D11 sin cambios respecto a examen previo.

Impresión:
Examen sin evidencias de diseminación intratorácica de enfermedad de base.